Informe de TC de tórax

Hallazgos:
Árbol tráqueo-bronquial principal permeable. Engrosamiento difuso de las paredes bronquiales, de predominio en lóbulos inferiores. Secreciones en el lumen de la tráquea y bronquio fuente izquierdo. Bandas lineales parenquimatosas en el lóbulo superior derecho, de aspecto residual. Bronquiectasias varicosas en el lóbulo medio, con atelectasia casi completa del mismo. Bronquiectasias cilíndricas en el lóbulo inferior izquierdo, el cual se encuentra disminuido de volumen. Opacidades centrolobulillares y árbol en brote hacia el lóbulo inferior izquierdo. Algunos nódulos pulmonares mal definidos en lóbulo superior izquierdo y língula, el mayor de 8 mm (imagen 224). Nódulo en vidrio esmerilado en el segmento basal lateral del lóbulo inferior derecho, el cual mide 5 mm (imagen 192). No se identifica derrame pleural ni focos de condensación. Menor densidad del parénquima pulmonar izquierdo, con escasas estructuras vasculares. Corazón de tamaño normal. Pericardio sin alteraciones. Grandes vasos mediastínicos de trayecto y calibre conservados. Ateromatosis aórtica. No se identifica linfonodos mediastínicos mayores a 10 mm. No se observan lesiones óseas traumáticas ni destructivas. Hernias diafragmáticas posteriores bilaterales, con contenido adiposo.

Impresión:
Bronquiectasias bilaterales y algunos signos de enfermedad de la vía aérea pequeña. Atelectasia del lóbulo medio. Nódulos pulmonares bilaterales de naturaleza indeterminada. Ateromatosis aórtica.